Descripción de hallazgos: Árbol traqueo-bronquial principal permeable. Atelectasias subsegmentarias del segmento medial del lóbulo medio. No se observa focos de condensación Pequeñas imágenes micronodulares calcificadas en el lóbulo inferior derecho adyacente a la cisura mayor que determinan leve retracción de esta. No se observa nódulos pulmonares sospechosos. Superficies pleurales sin alteraciones. Pericardio fino. Corazón de tamaño normal Grandes vasos mediastínicos de trayecto y calibre conservados. Tortuosidad en aorta descendente. Tenue calcificación en aorta descendente. No se observa linfonodos mediastínicos aumentados de tamaño. En el tejido adiposo en relación a la glándula mamaria derecha, se identifica un nódulo de 30 x 34 mm en sus ejes anteroposterior y transverso respectivamente, de bordes parcialmente definidos, lobulados y algunos de morfología espiculada. La lesión determina leve retracción del plano cutáneo circundante. Lesiones escleróticas, de bordes mal definidos en el aspecto anterior de los cuerpos vertebrales T9-T12 y acuñamiento anterior de T11-T12, que impresionan en relación a cambios degenerativos de los discos intervertebrales. Incurvación escoliótica dorsolumbar derecha. Tiroides levemente aumentada de volumen y estructura heterogénea. Gran hernia hiatal con ascenso gástrico al tórax.
Impresión diagnóstica: Nódulo en glándula mamaria derecha que debe corresponder a la lesión neoplásica conocida. Acuñamiento anterior de los cuerpos vertebrales T11-T12. Leve ateromatosis aórtica. Bocio leve.